TC DE TÓRAX

HALLAZGOS:
Árbol traqueo bronquial principal derecho permeable. Cambios post quirúrgicos de neumonectomía izquierda, con desviación ipsilateral de estructuras mediastínicas e hiperinsuflación compensatoria del pulmón derecho. No se observan masas ni nódulos sospechosos en relación al muñón. Clips quirúrgicos en el mediastino. Cavidad residual con engrosamiento pleural difuso y leve contenido líquido, sin cambios significativo con respecto a examen previo. Enfisema pulmonar paraseptal y centrolobulillar moderado, sin cambios significativos. No se observan focos de condensación ni neumotórax. Nódulo en vidrio esmerilado en el segmento basal lateral del lóbulo inferior derecho (imagen 212), de 5 mm, sin cambios. Corazón de tamaño conservado. Pericardio sin alteraciones. Grandes vasos mediastínicos de trayecto y calibre conservado. Ateromatosis aórtica y de troncos supraaórticos. No se observa linfonodos mediastínicos aumentados de tamaño. Esqueleto torácico sin alteraciones traumáticas ni infiltrativas evidentes. Reservorio de quimioterapia en hemitórax derecho, con extremo distal en vena cava inferior.

IMPRESIÓN:
Control de cáncer pulmonar izquierdo operado. Moderado enfisema pulmonar derecho. Pequeño nódulo pulmonar derecho en vidrio esmerilado, sin cambios. Ateromatosis aórtica.